Informe de TC de tórax
Descripción de hallazgos: Árbol traqueo-bronquial principal permeable. Atelectasias subsegmentarias bibasales. No se observa focos de condensación. Nódulo pericisural derecho con aspecto de linfonodo intrapulmonar. No se observa nódulos de carácter sospechoso. Ya no se aprecia el derrame pleural. Corazón de tamaño conservado. Grandes vasos mediastínicos de calibre normal. No se observa linfonodos mediastínicos aumentados de tamaño. No se aprecia lesiones óseas traumáticas ni destructivas.
Impresión: Atelectasias bibasales.